TC de tórax
Hallazgos: Aorta torácica de calibre y trayecto conservados en todos sus segmentos con algunas placas ateromatosas parietales calcificadas. La aorta ascendente mide 34 mm y la descendente 29 mm. Tronco de la arteria pulmonar de 24 mm de diámetro. No se observan defectos de llene en el árbol arterial pulmonar compatibles con trombos. Corazón de tamaño normal. Pericardio sin alteraciones. Linfonodos mediastínicos de tamaño normal. Árbol traqueo-bronquial principal permeable. Pequeña imagen nodular adosada a la pared de la tráquea intratorácica, sugerente de secreción. Pulmones hipoinsuflados con pequeñas atelectasias apicales izquierdas. No se observan imágenes de condensación ni nódulos. Superficies pleurales sin alteraciones. Esqueleto torácico sin lesiones.
Impresión: Pequeñas bandas atelectásicas apicales izquierdas. Mínima ateromatosis aórtica.